TC DE TÓRAX
HALLAZGOS: Árbol tráqueo-bronquial principal permeable. Engrosamiento bronquial. Se ha instalado un tubo de drenaje multipropósito pleural derecho. El derrame pleural derecho ha disminuido, siendo de cuantía leve. Persiste foco de condensación y atelectasia del lóbulo inferior derecho, asociado a opacidades en vidrio esmerilado que también compromete el lóbulo medio. En el lóbulo medio, el vidrio esmerilado también se asocia a engrosamiento septal. Algunas opacidades parcheadas en vidrio esmerilado en el lóbulo inferior izquierdo, con leve engrosamiento septal. Pequeño nódulo en vidrio esmerilado en el segmento superior del lóbulo inferior izquierdo, de 7 mm, sin cambios respecto a estudio previo (imagen 87). Nódulo de 4 mm en el segmento anterior del lóbulo superior derecho sin cambios significativos (imagen 90) Nódulo en el segmento apical del lóbulo superior derecho, de 7 mm, sin cambios respecto a estudio previo (imagen 65). Pequeñas imágenes quísticas pulmonares de derrame de aspecto enfisematoso. Corazón aumentado de tamaño con prótesis valvular mitral. Calcificaciones en la pared de la aurícula izquierda, inespecífica. El tronco de la arteria pulmonar y la aorta ascendente miden 42 mm, sin cambios respecto a estudio previo. Resto de grandes vasos mediastínicos de calibre conservado. Ateromatosis calcificada de la aorta y arterias coronarias. No se observa adenopatías mediastínicas. Catéter de reservorio de quimioterapia pectoral derecho con extremo distal en vena cava superior. Alambres de esternotomía indemnes, sin cambios. Esqueleto torácico sin evidencias de lesión ósea traumática ni destructiva.
IMPRESIÓN DIAGNÓSTICA: Derrame pleural derecho de menor cuantía respecto a estudio previo. Condensación y atelectasia en lóbulo inferior derecho. Signos de edema pulmonar de predominio derecho, posiblemente ex vacuo. Nódulos pulmonares bilateralas sin cambios. Signos de hipertensión pulmonar, sin cambios. Dilatación de aorta ascendente. Ateromatosis aortocoronaria.